HALLAZGOS: Tráquea y bronquios principales permeables. Pulmones de arquitectura conservada, leve enfisema paraseptal, con una bula en el ápice izquierdo de 23 mm. Atelectasia del segmento basal lateral del lóbulo inferior izquierdo. No se observa condensaciones. Pequeño nódulo de 4 mm en el segmento lingular (imagen 184). Derrame pleural bilateral, laminar a derecha y moderado a izquierda. No se observa linfonodos mayores de 10 mm. Catéter venoso central yugular izquierdo con extremo distal en vena cava superior. Catéter de hemodiálisis yugular derecho con extremo distal en vena cava inferior. Grandes vasos mediastínicos de calibre y trayecto conservado. Ateromatosis marginal del cayado de la aorta. Corazón de tamaño normal. Leve derrame pericárdico. Sonda enteral avanzada hacia cavidad gástrica. Esqueleto torácico sin lesiones infiltrativas. Signos de edema del tejido adiposo subcutáneo de la pared torácica.
IMPRESIÓN DIAGNÓSTICA: Derrame pleural moderado a izquierda y laminar a derecha. Leve derrame pericárdico. Atelectasia parcial basal izquierda. Leve enfisema pulmonar.